TC de tórax

Descripción de hallazgos:
Árbol tráqueo-bronquial principal permeable, con tubo endo traqueal bien posicionado. Sonda naso enteral con extremo distal acodado a nivel del arco aortico. Cateter venoso central a nivel de vena cava superior. Ateromatosis aortica y sub clavia izquierda, sin estenosis significativa. Tronco de arteria pulmonar levemente dilatada, mide hasta 30 mm de diámetro, se observa permeable sin evidencias de trombos intra luminales. Condensación de la totalidad del lóbulo inferior derecho, con broncograma aereo, sin áreas sugerentes de necrosis. Foco de condensación en segmento basal posterior izquierdo, posiblementecon componente atelectásico. No se observa derrame pleural ni signos de neumotorax. No se observa linfonodos mediastínicos aumentados de tamaño. Corazón aumentado de tamaño, sin evidencias de derrame pericardico.

Impresión:
Condensación del lóbulo inferior derecho compatible con neumonia. Foco de condensación basal izquierdo con componente de atelectasia. Acodadura de sonda naso enteral a nivel del esófago proximal. /addendum 12/22/2010 Addendum escrito por: dr [NOMBRE] Addendum: Se reevalúa examen observando una dilatación y abombamiento de la pared posterior de la traquea torácica a unos 5 cm. de la carina, determinado por el sitio de apoyo del balón de tubo traqueal., dicha alteracion se extiende por 3,7 cm. y alcanza a un diámetro de 2,8 cm. No se ve aire extraluminal. Ateromatosis aortica y sub clavia izquierda.